Tomografía computada de tórax

Hallazgos:
Árbol tráqueo-bronquial principal permeable. Pulmones bien insuflados, sin imágenes de condensación. Persiste nódulo en vidrio esmerilado de 12 mm en segmento apical del LSD, de leve mayor tamaño que en examen previo (medía 10 mm) lo que corresponde a una tasa de duplicación de 460 dias aproximadamente. Nódulo de 3 mm en segmento apical del LSD. No se observa derrame pleural. No se observa linfonodos mediastínicos aumentados de tamaño. Grandes vasos mediastínicos de trayecto y calibre normal. Corazón de tamaño normal.

Impresión:
Nódulo no sólido persistente en segmento apical del LSD. Puede corresponder a Hiperplasia adenomatosa atipica, adenoCa IS o mínimamente invasivo. Pequeño nódulo apical del LSD, de naturaleza indeterminada.